TC DE TÓRAX

HALLAZGOS:
Adecuado contraste de arteria pulmonar y ramas principales. No se observa defectos de llene sugerentes de trombos. El tronco de la arteria pulmonar se encuentra aumentado de calibre de hasta 38 mm. Corazón de tamaño conservado. Extensas calcificaciones en arterias coronarias. Aorta torácica con extensas placas de ateroma parcialmente calcificadas y una dilatación sacular trombosada en la región del istmo de aproximadamente 7 x 14 mm. Linfonodos mediastínicos de tamaño normal. Vía aérea principal permeable. No se observa focos de condensación. Opacidades pulmonares reticulares bilaterales asociadas a bronquiolectasias por tracción, de predominio periférico y basal. No se observan panalización como rasgo predominante. No se observa derrame pleural.

IMPRESIÓN:
Examen sin evidencias de tromboembolía pulmonar. Ateromatosis cálcica aórtica y coronaria. Pequeña dilatación sacular del istmo aórtico. Signos de enfermedad pulmonar difusa con elementos de fibrosis de patrón de posible UIP.